TOMOGRAFÍA COMPUTADA DE TÓRAX

HALLAZGOS:
Tráquea y bronquios principales permeables y de calibre normal. No se observan focos de condensación ni nódulos mayores de 3 mm. Gruesas calcificaciones valvulares aórticas asociado a dilatación de aorta ascendente, la cual presenta un diámetro máximo de 4.7 cm, compatible con estenosis pulmonar. Hipertrofia concéntrica del ventrículo izquierdo. No se observa linfonodos hiliares o mediastínicos aumentados de tamaño. Glándulas suprarrenales normales.

IMPRESIÓN:
Hallazgos compatibles con estenosis aórtica. Gruesas calcificaciones valvulares aórticas. Dilatación de aorta ascendente. Hipertrofia concéntrica del ventrículo izquierdo.